Tomografía computada de tórax
Hallazgos: Examen técnicamente adecuado, con buena opacificación de la arteria pulmonar y sus ramas. No se observan defectos de llene en el árbol arterial pulmonar compatibles con trombos. Tronco de la arteria pulmonar de 27 mm de diámetro. Cámaras cardiacas de tamaño conservado, con relación VD/VI menor a 1. No se observa derrame pericárdico. Grandes vasos mediastínicos de calibre conservados. No se observan linfonodos mediastínicos ni axilares aumentados de tamaño. Mínimo derrame pleural izquierdo. No se observa derrame pleural derecho. Árbol traqueo-bronquial principal permeable. Pulmones adecuadamente insuflados, sin imágenes de condensación. En esqueleto torácico no se observan lesiones óseas destructivas. En cortes superiores del abdomen dentro del estómago, se observan imágenes hiperdensas en fase arterial sin cambios significativos en fases tardías (sugerente de comprimidos), sin signos de extravasación del medio contraste.
Impresión diagnóstica: Examen sin evidencias de tromboembolismo pulmonar. Mínimo derrame pleural izquierdo.